Tomografía computada de tórax

Hallazgos:
Examen técnicamente adecuado, con buena opacificación de la arteria pulmonar y sus ramas. Se observan defectos de llene en el árbol arterial pulmonar compatibles con trombos , en la arteria principal derecha y segmentarias para el lóbulo inferior derecho , apico posterior izquierdo y del segmento basal posterior izquierdo Tronco de la arteria pulmonar de 25 mm de diámetro. Cámaras cardiacas de tamaño conservado, con relación VD/VI < 1. Grandes vasos mediastínicos sin alteraciones.Tenue placa calcificada en la aorta en el arco aortico y descendente No se observan linfonodos mediastínicos aumentados de tamaño. Superficies pleurales y pericardio sin alteraciones. Árbol traqueo-bronquial principal permeable. Pulmones adecuadamente insuflados, sin imágenes de condensación ni derrame pleural Pequeño nodulo solido de 3 mm en el lobulo inferior derecho. Esqueleto torácico sin lesiones traumáticas ni infiltrativas evidentes.

Impresión:
Tromboembolismo pulmonar bilateral sin signos de sobrecarga ventricular derecha Nódulo sólido indeterminado en LID Ateromatosis aortica